Informe de TC de tórax

Hallazgos:
Se obtuvo adecuada opacificación del territorio de arteria pulmonar. No se demostró defectos que sugieran la presencia de trombos. Corazón de tamaño normal, sin dilatación de VD. No se observa derrame pleural, ni pericárdico. No hay adenopatías mediastínicas. Tráquea y bronquios principales permeables. Fenómenos atelectásicos en ambas bases pulmonares. Aorta torácica de calibre normal.

Impresión:
Sin evidencia de trombo embolismo pulmonar. Atelectasia bibasal.